Tomografía computada de tórax

Descripción de hallazgos:
Árbol tráqueo-bronquial principal permeable. No se observan focos de condensación. Persiste la atelectasia parcial de aspecto cicatricial del lóbulo superior derecho asociado a opacidades lineales irregulares y algunas bronquiectasias. También se identifican algunas bronquiectasias en la língula. Enfisema centrolobulillar y paraseptal bilateral de predominio hacia los lóbulos superiores. El nódulo en vidrio esmerilado en el lóbulo medio persiste sin cambios significativos, mide 5 mm. Múltiples nódulos calcificados bilaterales, con aspecto de granulomas, sin cambios, el de mayor tamaño ubicado en el segmento anterior del lóbulo superior izquierdo mide 9 mm. Algunos focos de disminución de atenuación y de la vascularización pulmonar sugerente de bronquiolitis constrictiva, particularmente en la língula. Grandes vasos mediastínicos de trayecto y calibre normal. Placas de ateroma calcificado aorto-coronario. No se observa derrame pleural ni pericárdico. No se observa linfonodos mediastínicos aumentados de tamaño. Corazón de tamaño normal. Esqueleto óseo sin lesiones de aspecto destructivo ni infiltrativo.

Impresión:
Atelectasia cicatricial y bronquiectasias, mayor en el lóbulo superior derecho, de aspecto secuelar. Enfisema pulmonar. Algunos zonas de bronquiolitis constrictiva. Nódulo pulmonar derecho, sin cambios respecto al examen previo desde el año 2013. Ateromatosis aorto-coronaria.